Tomografía computada de tórax
Hallazgos: Examen técnicamente adecuado, con buena opacificación de la arteria pulmonar y sus ramas. No se observan defectos de llene en el árbol arterial pulmonar compatibles con trombos. Tronco de la arteria pulmonar de 24 mm de diámetro. Cámaras cardiacas de tamaño conservado, con relación VD/VI < 1. Grandes vasos mediastínicos sin alteraciones. Ateromatosis aórtica y coronaria. Adenopatías paratraqueales inferiores derechos, supraaórticos y paraaórticos de hasta 8 mm de diámetro menor. Superficies pleurales y pericardio sin alteraciones. Árbol traqueo-bronquial principal permeable. No se observan imágenes de condensación. Atelectasias subsegmentarias en el segmento apicoposterior del lóbulo superior izquierdo y en segmento basal anteromedial del lóbulo inferior izquierdo. Nódulo de 13 mm en el segmento lateral del lóbulo medio (imagen 155), en dos nódulos de 5 mm en el segmento basal lateral del lóbulo inferior derecho (imagen 192), pequeños nódulos de base pleural en el segmento apical del lóbulo superior derecho, língula, el segmento basal anteromedial del lóbulo inferior izquierdo y del segmento superior del lóbulo inferior derecho. Secuela de fractura del aspecto anterior del segundo arco costal derecho y del aspecto posterior del sexto arco costal izquierdo. Proceso expansivo osteolítico con componente partes blandas del cuarto arco costal derecho que realza con el uso medio contraste, mide 82 x 21 mm y otro de menor tamaño pero iguales características, en el aspecto posterior del octavo arco costal izquierdo, este último mide 20 x 34 mm en el eje axial. Fractura por aplastamiento de T5 asociado a algunas áreas osteolíticas y componente de partes blandas, con compromiso de la unión costovertebral derecha y del pedículo derecho. Lesiones osteolíticas en apófisis espinosa de T5, T6 y T8. Cambios postquirúrgicos de mastectomía izquierda.
Impresión: Examen sin evidencias de tromboembolismo pulmonar. Nódulos pulmonares bilaterales, asociado a adenopatías mediastínicas, de aspecto indeterminado. Múltiples lesiones costales y vertebrales, con componente de partes blandas que sugieran ser de origen metastásico.